Tomografía computada de tórax

Descripción de hallazgos:
Lobectomía superior izquierda. Pulmones bien insuflados, sin sombras de condensación. Nódulo en vidrio esmerilado en el segmento posterior del lóbulo superior derecho, sin variaciones respecto control previo. Imagen quistica subpleural del segmento anterior del lóbulo superior derecho sin cambios. Ha aparecido un nódulo con atenuación en vidrio esmerilado en el segmento superior del lobulo inferior izquierdo, de 1 cm de diámetro. No se observa derrame pleural. No se observa linfonodos mediastínicos aumentados de tamaño. Corazón de tamaño normal. Grandes vasos mediastínicos de trayecto y calibre normal. Clips de marcación mamario derecho

Impresión:
Nódulo en vidrio esmerilado estable en tamaño y lesión quística del lobulo superior derecho sin cambios. Nódulo con atenuación en vidrio esmerilado de aparición reciente en el pulmón izquierdo.